Tomografía computada de tórax
Hallazgos: Examen limitado parcialmente por artefacto de movimiento. Árbol traqueo-bronquial principal permeable. No se observa imágenes de condensación ni nódulos. Derrame pleural leve, simétrico y bilateral, sin signos de organización Atelectasias parciales de ambos lóbulos inferiores y bandas atelectásicas lingulares. Corazón aumentado de tamaño en forma global. Calcificaciones en la válvula aórtica. No se observa derrame pericárdico. Tronco de la arteria pulmonar aumentado de calibre, mide 30 mm. El resto de los vasos mediastínicos de calibre y trayecto conservado. Ateromatosis aórtica y de vasos coronarios. No se observa linfonodos mediastínicos aumentados de tamaño. Esqueleto torácico sin lesiones traumáticas ni infiltrativas evidentes. Colelitiasis como hallazgo incidental.
Impresión diagnóstica: Derrame pleural bilateral y atelectasias basales en relación al derrame. Cardiomegalia. Leve aumento calibre de la arteria pulmonar. Ateromatosis aórtica y de vasos coronarios. Colecistolitiasis.